Tomografía computada de tórax

Hallazgos:
Árbol traqueo bronquial principal permeable, engrosamiento peribronquial con bronquiectasias por tracción No se identifica derrame pleural ni neumotórax. Progresión del componente fibroso de la enfermedad pulmonar intersticial conocida, con panalización de predominio en lóbulos superiores. Aumento de la opacidades reticulares y en vidrio esmerilado de distribución tanto peribroncovascular como periferica, con predominio basal asociado a mayor cantidad de quistes aislados y lobulos hiperlucidos que sugieren atrapamiento aereo. Atelectasia parcial del segmento medial del lóbulo medio y língula, sin cambios. No se identifican focos de condensación. Nódulos pulmonares en el segmento apical del lóbulo superior derecho (imagen 73) y basal lateral del lóbulo inferior derecho (imagen 184) sin cambios en relación a control previo. Cardiomegalia asociada a un aumento del diámetro del tronco de la arteria pulmonar de 35 mm, sin cambios significativos Placas de ateroma en aorta, ramas principales y arterias coronarias. Cambios por cirugía de revascularización coronaria. Linfonodos mediastínicos de mayor tamaño que en estudio previo, miden hasta 15 mm de diámetro menor. Las imágenes del abdomen superior muestran calcificación de pared vesicular, sin cambios. Tiroides aumentada de tamaño, sin cambios.

Impresión:
Progresión de la enfermedad pulmonar intersticial con patrón sugerente de neumonía intersticial por hipersensibilidad, con mayor componente fibroso y panalización. Nódulos pulmonares sin cambios en relación a estudio previo. Cardiomegalia con algunos signos de hipertensión pulmonar Cardiopatia coronaria operada. Vesícula en porcelana. Bocio.